TC de tórax

Descripción de hallazgos:
Vía aérea principal permeable. Impactaciones mucosas en la vía aérea distal del lóbulos superiores. No se observa focos de condensación ni nódulos pulmonares. Vena yugular interna derecha pequeña, posiblemente por secuelas de trombosis. Restantes vasos mediastínicos de calibre normal y permeables. Corazón de tamaño normal. Calcificaciones en arterias coronarias. No se observaron adenopatías ni derrame pleural. Sin lesiones óseas de carácter destructivo.

Impresión:
Sin evidencia de diseminación torácica.